Informe de TC de tórax

Hallazgos:
Examen técnicamente adecuado, con buena opacificación de la arteria pulmonar y sus ramas. Defecto de llene en la arteria pulmonar derecha en su porción lobar superior para lóbulo medio. Tronco de la arteria pulmonar de 24 mm de diámetro. Cámaras cardiacas de tamaño conservado, con relación VD/VI en el límite superior de la normalidad. Grandes vasos mediastínicos sin alteraciones. Adenopatía hiliar derecha de 14 mm. Linfonodos mediastínicos prominentes. Superficies pleurales y pericardio sin alteraciones. Árbol traquebronquial principal permeable. Pulmones adecuadamente insuflados, sin imágenes de condensación ni nódulos. Signos del halo reverso periférico en segmento superior del lóbulo inferior derecho, que podría reflejar infarto pulmonar, sin embargo no se identifican defectos de llene hacia dicho segmento pulmonar. Esqueleto torácico sin lesiones.

Impresión diagnóstica:
Tromboembolismo pulmonar, sin signos de sobrecarga derecha asociado a posible imagen de infarto pulmonar. Adenopatía hiliar derecha.